Informe de TC de tórax
Hallazgos: Examen técnicamente limitado por artefacto de movimiento. Tubo traqueal a 24 mm de la carina. Árbol traqueo-bronquial principal permeable. Extensos focos de condensación bilaterales multisegmentarios, de predominio en pulmón izquierdo, donde compromete todos los segmentos. A derecha, se observan focos de condensación basales con algùn componente atelectásico, y focos parcheados de condensación y vidrio esmerilado en lóbulo superior y medio. Superficies pleurales y pericardio sin alteraciones. Corazón de tamaño normal. Grandes vasos mediastínicos de trayecto y calibre normales. Cateter yugular derecho con extremo distal insinuado en aurícula derecha. Adenopatías paratraqueales derechas de hasta 12 mm. Esqueleto torácico con cambios degenerativos.
Impresión diagnóstica: Focos de condensación bilaterales multisegmentarios, de predominio basal y a izquierda. Dada su distribución es posible plantear etiología aspirativa dentro de otros diagnósticos diferenciales. Correlacionar con antecedentes clínicos y exámenes de laboratorio. Adenopatías paratraqueales.